Tomografía computada de tórax

Descripción de hallazgos:
Examen técnicamente adecuado, con buena opacificación de la arteria pulmonar y sus ramas. No se observan defectos de llene en el árbol arterial pulmonar compatibles con trombos. Tronco de la arteria pulmonar de 32 mm de diámetro. Corazón de tamaño aumentado a principalmente de las cavidades izquierdas. Relación VD/VI < 1. Reflujo de contraste a vena cava inferior y vena ácigos de calibre aumentado Leve derrame pericárdico. Aorta ascendente de 36 mm y descendente de 30 mm, de trayecto normal. No se observan linfonodos mediastínicos aumentados de tamaño. Árbol traqueo-bronquial principal permeable. Engrosamiento bronquial bilateral de predominio central. Aumento atenuación en vidrio esmerilado y engrosamiento de septos interlobulillares en la regiones superiores Moderado a severo derrame pleural bilateral asociado a atelectasias bibasales. Mosaico de perfusión, de probable origen vascular. Esqueleto torácico con cambios degenerativos, sin lesiones traumáticas ni infiltrativas evidentes. Hernia hiatal por deslizamiento.

Impresión:
Examen sin evidencias de tromboembolismo pulmonar. Aumento del tamaño cardiaco. Signos de edema pulmonar. Dilatación de la arteria pulmonar que sugiere hipertensión pulmonar.